TC DE TÓRAX
HALLAZGOS: Árbol traqueo-bronquial principal permeable. Persisten las opacidades centrolobulillares agrupadas en el segmento basal posterior del lóbulo inferior izquierdo, algo menos densas y numerosas respecto a examen previo. No se observan nódulos pulmonares sospechosos. Superficies pleurales y pericardio sin alteraciones. Corazón de tamaño normal. Grandes vasos mediastínicos de trayecto y calibre normales. Finas placas ateromatosas cálcicas en arco aórtico. No se observan linfonodos mediastínicos, hiliares ni axilares aumentados de tamaño. Reservorio de quimioterapia pectoral izquierdo con extremo distal del catéter en vena cava superior. No han aparecido lesiones óseas traumáticas ni destructivas.
IMPRESIÓN DIAGNÓSTICA: Examen sin evidencias de diseminación torácica primario conocido. Opacidades centrolobulillares basales izquierdas, de posible etiología inflamatorio - Infeccioso, de discreta menor cuantía respecto al estudio previo. Mínima ateromatosis aórtica.